Tomografía computada de tórax
Descripción de hallazgos: Árbol traqueo- bronquial principal permeable. Engrosamiento de las paredes bronquiales bilateral. No se observa imágenes de condensación. Densidades lineales pleuroparenquimatosas retráctiles en los lóbulos superiores, mayor a izquierda y lóbulo medio, asociadas a bronquiectasias cilíndricas y calcificaciones en el lumen bronquial, de aspecto cicatricial. El pulmón izquierdo presenta tenue patrón en mosaico, con algunas áreas de menor densidad con menor número de estructuras vasculares, lo que puede corresponder a bronquiolitis constrictiva. Pequeños nódulos de 4 mm en segmento basal lateral del lóbulo inferior izquierdo (imagen 187) y de 3 mm en segmento anterior del lóbulo superior derecho (imagen 76). Pequeño quiste enfisematoso de 8 mm en el segmento anterior de lóbulo superior derecho. No se observa derrame pleural ni pericárdico. Corazón de tamaño normal. Grandes vasos mediastínicos de trayecto y calibre normales. Ateromatosis cálcica de la raíz aórtica, arco aórtico y aorta descendente. No se observa adenopatías mediastínicas. Linfonodos mediastínicos e hiliares derechos calcificados. Esqueleto torácico sin lesiones traumáticas ni destructivas. Hemangioma en el cuerpo vertebral L1. Pequeña imagen hipodensa hepática en el segmento VIII de 7 mm, de aspecto quístico. Tráquea imagen similar de 68 mm en el polo superior del riñón izquierdo. Leve dilatación de la vía biliar extrahepática hasta 10 mm en el colédoco.
Impresión: Cambios de aspecto secuelar pulmonares bilaterales, posiblemente post TBC. Pequeños nódulos pulmonares inespecíficos. Ateromatosis cálcica de la aorta.